INFORME DE TC DE TÓRAX

HALLAZGOS:
Árbol tráqueo-bronquial principal permeable. Grandes vasos mediastínicos de trayecto normal. Dilatación de aorta ascendente de 49 mm. Ateromatosis aortica y coronaria. Pulmones bien insuflados. Engrosamiento septal y peribroncovascular asociado a áreas de vidrio esmerilado de predominio gravitatorio dependientes. Derrame pleural bilateral mayor a derecha, asociado a atelectasia pasiva de segmentos basales. Se observa linfonodo paratraqueal superior derecho de 9 mm, hallazgo común en congestión pulmonar. Cardiomegalia a expensas de cavidades izquierdas, con reflujo de medio de contraste a vena cava inferior. Calcificaciones de la válvula aórtica. Leve derrame pericárdico. En cortes de abdomen, se observa vesícula en porcelana.

IMPRESIÓN DIAGNÓSTICA:
Signos de congestión pulmonar. Derrame pleural bilateral mayor a derecha. Dilatación de aorta ascendente y calcificación de la válvula aórtica. Cardiomegalia asociado a derrame pericárdico. Ateromatosis aórtica y coronaria. Vesícula en porcelana.